TC de tórax

Hallazgos:
Vía aérea principal permeable. No se observa focos de condensación. Leve enfisema pulmonar de predominio centrolobulillar. Nódulos pulmonares bilaterales sólidos, de distribución al azar, que varían entre 2 y 12 mm, algunos de discreto menor tamaño, p.ej. un nódulo endobronquial del segmento superior del lóbulo inferior izquierdo que medía 13 mm ahora mide 11 mm y un nódulo del segmento anterior del lóbulo superior derecho que medía 8 mm ahora mide 70 mm (imagen 95). Bandas parenquimatosas asociadas a leve dilatación bronquiolar y signos de atrapamiento aéreo de aspecto secuelar en la língula. No se observa derrame pleural. Grandes vasos mediastínicos permeables y de calibre conservado. Placas de ateroma parcialmente calcificadas aórticas y en el origen de los troncos supraaórticos. Corazón de tamaño normal. Calcificaciones en los planos valvulares aórtico y mitral, no se observa derrame pericárdico. Linfonodo paracardíaco derecho levemente aumentado de tamaño, mide 6 mm, sin cambios Masa mamaria sólida derecha, que alcanza el plano cutáneo, mide aproximadamente 33 mm en su eje mayor en el plano axial y se acompaña de adenopatías axilares ipsilaterales de hasta 26 mm, también estables en tamaño. Ha aparecido una lesión osteolítica en la glenoides derecha.

Impresión:
Masa mamaria derecha asociada a adenopatías axilares ipsilaterales y nódulos pulmonares bilaterales compatibles con implantes secundarios. Aparición de una lesión osteolítica escapular derecha. Enfisema pulmonar. Ateromatosis aortocoronaria.